Hallazgos:
Árbol traqueo-bronquial principal permeable. Bronquiectasias cilíndricas en lóbulo medio, lóbulo superior izquierdo y lóbulos inferiores. No se observa imágenes de condensación ni nódulos sospechosos. Atelectasias lineales de lóbulos inferiores, medio y língula. Leve enfisema cenntrolobulillar y paraseptal de lóbulos superiores. Superficies pleurales sin alteraciones. Corazón de tamaño aumentado. Grandes vasos mediastínicos de trayecto normal. Pequeña dilatación sacular del arco aórtico. Ateromatosis severa de aorta, coronarias y vasos supraaórticos. Calcificación del anillo mitral. No se observa linfonodos mediastínicos aumentados de tamaño. Esqueleto torácico sin lesiones traumáticas ni infiltrativas evidentes. Pequeña hernia hiatal por deslizamiento.

Impresión diagnóstica:
Enfisema pulmonar leve. Bronquiectasias bilaterales. Cardiomegalia. Ateromatosis severa aorto-coronaria y de vasos supraaórticos. Pequeño aneurisma sacular del arco aórtico. Pequeña hernia hiatal.